Tomografía computada de tórax
Descripción de hallazgos: Examen técnicamente adecuado, con buena opacificación de la arteria pulmonar y sus ramas. No se observan defectos de llene en el árbol arterial pulmonar compatibles con trombos. Tronco de la arteria pulmonar de 27 mm de diámetro. Relación VD/VI < 1. Ambos valores en rango normal. Proceso infiltrativo central hiliar izquierdo que rodea e invade las estructuras broncovasculares y se extiende al mediastino. Grandes masas mediastínicas heterogéneas con densidad de partes blandas, que impresionan corresponder a conglomerados adenopáticos a nivel subcarinal, pre traqueal, peri bronquiales e hiliar izquierdo midiendo en sus ejes mayores 11, 8 x 10, 7 x 6,8 cm, a este ultimo nivel desplaza a la arteria pulmonar izquierda posterior y sus ramas para los segmentos basales determinando flujo filiforme de estas a distal asociado a hipertrofia de las arterias bronquiales. La vena pulmonar izquierda se observa hipodensa, con escaso contraste en su interior. A distal en el lóbulo inferior el árbol arterial se observa ocupado por imagen con densidad de partes blandas de aspecto tumoral. En el segmento basal lateral izquierdo se observa masa pulmonar de base pleural, heterogénea y asociada retracción del parénquima adyacente de 32 x 24 mm. Corazón de tamaño normal. Árbol traqueo-bronquial principal permeable, con engrosamiento irregular a nivel de su tercio medio de hasta 8 mm con estenosis significativa del calibre a este nivel. Extenso enfisema centrolobulillar y para septal bilateral, de predominio apical, donde se observan algunas bulas, las mayores a derecha de hasta 5,8 cm. de diámetro mayor. Adenopatías cervical derecha de 15 mm. Discreto derrame pleural izquierdo.
Impresión diagnóstica: Examen sin evidencias de tromboembolismo pulmonar. Gran proceso infiltrativo hiliar izquierdo de aspecto neoplásico y masas mediastínicas compatible con conglomerados adenopáticos. Invasión y estenosis secundaria del tercio medio de la traquea. Masa pulmonar basal izquierda. Extenso enfisema centrolobulillar y para septal bilateral.